Informe de TC de tórax
Hallazgos: Vía aérea principal permeable. No se observa focos de condensación. Cambios postquirúrgicos pulmonares bilaterales. De los nódulos pulmonares que se controlan, el nódulo del segmento apical del lóbulo superior derecho (63) ha aumentado de 2 a 4 mm, el del segmento anterior del lóbulo superior derecho adyacente a un plano de sutura (103) ha aumentado de 7 a 9 mm, el del segmento basal anterior del lóbulo inferior derecho ha aumentado de 3 a 4 mm, otro subpleural del mismo segmento (201) ha aumentado de 5 a 7 mm. Algunos pequeños nódulos subpleurales basales derechos también han aumentado de tamaño y ha aparecido un nódulo subpleural de 14 mm en el segmento basal anterior del lóbulo inferior derecho (191). No se observa nódulos pulmonares a izquierda. No ha aparecido neumotórax ni derrame pleural. Grandes vasos mediastínicos permeables y de calibre normal. Corazón de tamaño normal, no se observa derrame pericárdico. No se identificaron adenopatías por criterio de tamaño. Pequeñas imágenes focales hepáticas hipodensas bilaterales, de aspecto quístico.
Impresión: Aumento de tamaño de los nódulos pulmonares derechos y aparición de un nódulo subpleural basal derecho.